Antecedentes:
Obs embolia pulmonar. Endocarditis infecciosa.

Descripción de hallazgos:
En el territorio vascular pulmonar no se observan defectos de llene que sugieran trombos. El tronco de la arteria pulmonar de calibre conservado. Corazón de tamaño normal, sin signos sugerentes de sobrecarga derecha. Aorta torácica de trayecto y calibre conservado. Adenopatías mediastínicas en todos los compartimentos de hasta 17 mm de diámetro, de estructura homogénea, sin signos de necrosis. Adenopatías hiliares izquierdas. Adenopatías cervicales inferiores bilaterales de hasta 16 mm en el eje menor. Tráquea y bronquios permeables. No se observan focos de condensación. Bandas atelectásicas bilaterales de predominio basal. Opacidad lineal de aspecto cicatricial en el lóbulo superior izquierdo con bronquiectasias. Superficies pleurales normales. Estructura ósea sin lesiones destructivas o infiltrativas.

Impresión diagnóstica:
Examen sin hallazgos sugerentes de tromboembolismo pulmonar. Adenopatías mediastínicas, hiliares izquierdas y cervicales inferiores bilaterales.